TC de tórax

Hallazgos:
El árbol tráqueo bronquial principal se observa permeable. Corazón de tamaño normal. Foco de condensación del segmento anterior del lóbulo superior derecho con zonas de atenuación en vidrio esmerilado en el parénquima adyacente. En su espesor se observa una imagen ahusada hipodensa de aproximadamente 2,8 cm. Esta imagen posiblemente corresponde a la opacidad focal identificada en radiografía de tórax previa a la aparición del foco de condensación y podría corresponder a un broncocele. En el borde inferior del foco de condensación se observa otra zona hipodensa periférica que puede corresponder a zona de abscedación. Grandes vasos mediastínicos de configuración habitual. No observo derrame pericárdico ni derrame pleural. Linfonodo mediastincio paratraqueal derecho aumentado de tamaño

Impresión diagnóstica:
Condensación del lóbulo superior derecho con zona hipodensa sospechosa de abscedación. La otra imagen focal hipodensa parece corresponder a lesión preexistente ¿broncocele? Adenopatías mediastínicas paratraqueales derechas.